TC de tórax
Hallazgos: Árbol traqueo-bronquial principal permeable. Engrosamiento de paredes bronquiales. Enfisema paraseptal, centrolobulillar y panacinar, predominantemente en lóbulos superiores, con escasas bulas de hasta 30 mm. No se observan imágenes de condensación ni nódulos. Superficies pleurales y pericardio sin alteraciones. Grandes vasos mediastínicos sin alteraciones. La arteria pulmonar mide 27 mm, la aorta ascendente 36 mm y la descendente 28 mm. Calcificaciones parietales aórticas y de arterias coronarias. Linfonodos mediastínicos de tamaño normal. Corazón de tamaño normal Esqueleto torácico sin lesiones.
Impresión: Enfisema pulmonar. Ateromatosis aortica y coronaria.